Informe de TC de tórax

Hallazgos:
Árbol tráqueo-bronquial principal permeable. Grandes vasos mediastínicos de trayecto y calibre normal. Calcificaciones en aorta torácica y emergencia de arteria subclavia izquierda. Pulmones bien insuflados, sin focos de condensación Nódulos subpleurales de 3.5 mm en segmento apical y otro de 3 mm en el segmento anterior del lóbulo superior derecho. Nódulos de 5 y 2 mm en segmento superior del lóbulo inferior izquierdo. Derrame pleural derecho de moderada cuantía. Numerosos linfonodos mediastínicos aumentados de tamaño, paratraqueales, prevasculares, aortopulmonares y subcarinales. Corazón de tamaño normal. Adenopatías axilares bilaterales, en mayor número a derecha. Importante edema en pared torácica derecha, particularmente en relación a la mama. Espondilosis dorsal.

Impresión:
Linfonodos mediastínicos aumentados de tamaño. Nódulos en lóbulos superior derecho e inferior izquierdo de carácter indeterminado. Derrame pleural derecho de moderada cuantía. Edema de pared torácica derecha.